INFORME DE TC DE TÓRAX

HALLAZGOS:
Vía aérea principal permeable. Engrosamiento difuso de las paredes bronquiales y algunas impactaciones mucosas en la vía aérea distal en los lóbulos inferiores. Asimetría a nivel de las cuerdas vocales, con densidad de partes blandas de 4 mm de espesor a derecha. No se observa focos de condensación. Nódulo subsólido del 4 mm en el segmento apical del lóbulo superior derecho (imagen 80). No se observa otros nódulos pulmonares. Nódulo calcificado en el lóbulo medio, benigno. Osificaciones dendritiformes en la periferia del segmento lateral del lóbulo medio, segmento anterior del lóbulo superior izquierdo y en los lóbulos inferiores, mayor a derecha. No se observa derrame pleural. Superficie pleural lisa. Grandes vasos mediastínicos de calibre normal. Placas de ateroma calcificadas parietales aórticas. Corazón de tamaño normal. Calcificaciones en arterias coronarias y en el anillo mitral. No se observa derrame pericárdico. No se identifica adenopatías mediastínicas, hiliares ni axilares. Algunos linfonodos calcificados mediastínicos derechos. Pequeño nódulo hiperdenso en el lóbulo tiroideo derecho, de 5 mm. Pequeña hernia hiatal por deslizamiento. Pequeñas hernias diafragmáticas posteriores con contenido adiposo. Esqueleto torácico sin lesiones de tipo infiltrativo. Secuelas de fracturas costales anteriores derechas. Nódulos hipodensos hepáticos y en el riñón derecho, de aspecto quístico, el mayor en los segmentos V - VI del hígado de 6,7 cm. Algunos divertículos en colon transverso, sin signos de complicación.

IMPRESIÓN:
Osificaciones dendritiformes bilaterales. Engrosamiento de cuerda vocal derecha, que se sugiere estudiar dirigidamente. Ateromatosis aortocoronaria. Pequeña hernia hiatal.